Tomografía computada de tórax
Antecedentes clínicos: Baja de peso en estudio.
Hallazgos: Tráquea y bronquios permeables No se observan focos de condensación o nódulos sospechosos. Escasas opacidades hipoventilatorias posteriores. No se observa derrame pleural. Aorta torácica y arteria pulmonar de calibre conservado. Corazón de tamaño normal. No se observan adenopatías hiliares o mediastínicas. Linfonodos cervicales inferiores y axilares normales. Estructura ósea sin lesiones destructivas o infiltrativas.
Impresión diagnóstica: Examen sin hallazgos significativos.